Tomografía computada de tórax
Hallazgos: Persisten los nódulos pulmonares bilaterales sin cambios al comparar con estudio anterior. Banda lineal de aspecto cicatricial basal derecha. No se observan focos de condensación. Superficies pleurales normales. Grandes vasos y corazón sin cambios. Linfonodos hiliares y mediastínicos normales. No se observan lesiones óseas.
Impresión diagnóstica: Nódulos pulmonares estables al comparar con estudio anterior.